Informe de TC de tórax
Descripción de hallazgos: A nivel del istmo aortico se observa Imagen hipodensa polipoidea endoluminal, pediculada, adosada a la pared inferior, adyacente a una placa mixta. Defecto de llene completo de la arteria iliaca interna derecha desde su origen a distal. Adecuada opacificación de la arteria pulmonar y de sus ramas principales. No se observan defectos de llene sugerentes de trombos. El tronco de la arteria pulmonar mide 2,8 cm. Árbol tráqueo-bronquial principal permeable. Corazón de tamaño normal. Relación VD/VI menor a 1. Pulmones bien insuflados, sin sombras de condensación ni nódulos. No se observa derrame pleural. No se observa linfonodos mediastínicos aumentados de tamaño. Hernia hiatal por deslizamiento del fondo gástrico. Bazo con imágenes hipodensas en cuña, compatibles con infartos. En riñón izquierdo se observa también imagen hipondesa cortical compatible con infarto
Impresión: Imagen compatible con accidente de placa del istmo aortico con trombo pediculado y embolización esplénica, renal y a arteria iliaca interna derecha.